Informe de TC de tórax

Descripción de hallazgos:
Examen con buena opacificación de la arteria pulmonar y sus ramas. No se observa defectos de llene en el árbol arterial pulmonar compatibles con trombos. Tronco de la arteria pulmonar de calibre 27mm de diámetro. Resto de los grandes vasos mediastínicos de calibre y trayecto normales. Extensa ateromatosis aortocoronaria y de vasos supraaórticos, con estenosis mayor del 50% del segmento proximal de la AC común izquierda. Aurícula izquierda aumentada de tamaño, con relación VD/VI < 1. Aumento de grosor de las paredes del VI. No se identifica derrame pericárdico. Moderado derrame pleural bilateral, con densidad de agua y sin signos de organización. No se observa linfonodos mediastínicos mayores de 10 mm. Tráquea y bronquios principales permeables. Atelectasias parciales de los lóbulos inferiores, medio y língula. No se identifica nódulos pulmonares sospechosos en los segmentos evaluados. Trazas de enfisema centroacinar. Esqueleto torácico sin lesiones traumáticas ni destructivas. Nódulo tiroideo derecho hipodenso.

Impresión:
Examen sin evidencias de tromboembolismo pulmonar. Derrame pleural bilateral moderado asociado a atelectasias parciales de los lóbulos inferiores, medio y língula. Dilatación auricular izquierda e hipertrofia ventricular izquierda. Ateromatosis aortocoronaria y de vasos supraaorticos, con estenosis significativa de la carótida común izquierda proximal. Nódulo tiroideo derecho.